Descripción de hallazgos: Árbol traqueo-bronquial principal permeable. Pulmones adecuadamente insuflados, sin imágenes de condensación ni nódulos sospechosos. Superficies pleurales y pericardio sin alteraciones. En el mediastino anterior se identifica una masa lobulada, con densidad de partes blandas, de bordes bien definidos, de realce homogéneo, que no impresiona invadir estructuras adyacentes, que mide 4 x 5 x 4 cm. Corazón de tamaño normal. Grandes vasos mediastínicos de trayecto y calibre normales. Aorta de trayecto, diámetro y calibre normal.No hay evidencias de hematoma mural agudo, no se identifica disección ni placas de ateroma significativas. No se observan linfonodos mediastínicos aumentados de tamaño.
Impresión: Examen negativo para disección aortica. Masa en mediastino anterior, inespecífica, podría corresponder a un timoma.